TOMOGRAFÍA COMPUTADA DE TÓRAX
HALLAZGOS: El examen demuestra una colección pleural derecha con realce parietal significativo y burbujas compatible con un empiema, que tiene un espesor de 10 cm aproximadamente. En el pulmón derecho subyacente la masa que fue descrita ha aumentado de tamaño, y presenta mayor necrosis, resultado en oclusión bronco vascular completa del lóbulo inferior derecho, desplazamiento también significativamente el corazón, comprimiendo la aurícula izquierda, no existe flujo a través de las venas pulmonares yderechas. El tronco de la arteria pulmonar es de calibre normal, mide 2,7 cm, y no se demuestra imágenes de tromboembolismo, sin embargo las ramas para el lóbulo medio e inferior derecho se encuentran rodeadas por el tumor, y esta última se encuentra ocluida. Vena cava superior permeable. Aorta torácica permeable, con ateromatosis del arco. Persisten extensas adenopatías mediastínicas paratraqueales inferiores subcarinales de mayor tamaño que en estudio previo (hasta 3,2 cm). Derrame pleural izquierdo de leve cuantía asociado a una condensación atelectásica basal. Tráquea y vía aérea centrales permeables. Nódulo supra renal izquierdo, que actualmente mide 2,5 cm. Aspecto nodular de la supra renal derecha.
IMPRESIÓN: Control de neoplasia pulmonar avanzada, aspecto de un empiema pleural derecho no evidente en estudio previo. Aumento de tamaño tanto de la lesión tumoral principal como de las adenopatías mediastínicas. No se demostró trombo embolismo. Oclusión tumoral de la rama lobar inferior derecha de la arteria pulmonar. Lesiones supra renales bilaterales compatibles con implantes secundarios. Leve derrame pleural izquierdo.